Tomografía computada de tórax
Hallazgos: Árbol traqueo-bronquial principal permeable. Pulmones sin imágenes de condensación. Opacidades lineales periféricas bibasales, con tenue aumento atenuación en vidrio esmerilado adyacente, sin otros hallazgos asociados. Banda atelectásica en la base derecha. Atelectasia cicatricial en el segmento apicoposterior del lóbulo superior izquierdo asociado a bronquiectasias cilíndricas y quísticas. Bronquiectasias cilíndricas leves en ambas bases pulmonares. Nódulo de 8 mm en el segmento apical del lóbulo superior derecho (imagen 35). Superficies pleurales y pericardio sin alteraciones. Corazón aumentado de tamaño. Ateromatosis calcificada aórtica, coronaria y de vasos supraaórticos. La arteria pulmonar mide 30 mm, resto de grandes vasos mediastínicos de trayecto y calibre normales. No se observan linfonodos mediastínicos aumentados de tamaño. Marcapasos en región pectoral derecha con electrodos en aurícula y ventrículo derecho. Esqueleto torácico sin lesiones traumáticas ni infiltrativas evidentes.
Impresión: Opacidades lineales en las bases que pueden corresponder a un hallazgo normal para la edad del paciente y eventualmente una enfermedad intersticial inicial. Se sugiere controlar. Atelectasia cicatricial apical izquierda, asociado a bronquiectasias. Bronquiectasias cilíndricas leves basales bilaterales. Nódulo pulmonar derecho inespecífico. Cardiomegalia, marcapasos bicameral.